DESCRIPCIÓN DE HALLAZGOS: Árbol traqueo-bronquial principal permeable. No se observa focos de condensación. Banda cicatricial del segmento superior del lóbulo inferior derecho, estable. Tenue retículo cortical basal posterior derecho, sin cambios. Estabilidad de los nódulos del lóbulo superior derecho (imágenes 74, 93, 1112) y del segmento lateral del lóbulo inferior izquierdo (imágenes 184 y 215). No han aparecido nuevos nódulos. Superficies pleurales y pericardio sin alteraciones. Corazón de tamaño levemente aumentado, a expensas de las aurículas. Calcificaciones en arterias coronarias. Grandes vasos mediastínicos de trayecto y calibre conservados. Placas de ateroma parcialmente calcificadas del arco aórtico, troncos supraaórticos y aorta descendente. No se observa adenopatías mediastínicas ni axilares. Nódulos tiroideos bilaterales, uno a izquierda con calcificaciones gruesas, sin cambios significativos. Pequeña hernia hiatal por deslizamiento. Esqueleto torácico sin lesiones destructivas evidentes. Hemangioma en cuerpos vertebrales de T5, T7, T11 y L1, sin cambios.
IMPRESIÓN: Estabilidad de los nódulos pulmonares bilaterales. Resto del estudio sin cambios significativos que consignar.